Hallazgos: Artefacto de movimiento respiratorio que limita la interpretación del examen. En el hemicuerpo derecho y en la pared torácica posterior izquierda se observa extensas malformaciones vasculares, con aferentes desde la arteria subclavia derecha y de arterias intercostales, con un gran lago vascular en la pared torácica lateral derecha de aproximadamente 10 x 10 cm, asociado a flebolitos y a aumento de volumen de partes blandas, que compromete el plano celular subcutáneo y muscular. Dan eferentes a venas cava superior e inferior, a través de venas varicosas mediante el sistema ácigos y hemiácigos, que se encuentra dilatado y través de venas intraabdominales a vena cava inferior y vena renal izquierda. Destaca una eferente intercostal izquierda a vena hemiácigos con trayecto intrarraquídeo. Dilatación de arterias intercostales derechas. Aumento de la densidad parcheado en el plano adiposo subcutáneo de la pared toracoabdominal derecha, que sugiere compromiso linfático asociado. Vena cava superior y segmento torácico de la vena cava inferior de calibre normal. Aorta torácica y tronco de la arteria pulmonar de calibre normal. Cámaras cardíacas de tamaño conservado. Árbol traqueo-bronquial principal permeable. Nódulos subpleurales de 11 mm en el segmento posterior del lóbulo superior derecho, de 5 mm basal posterior del lóbulo inferior izquierdo y de 7 mm en el segmento basal lateral del lóbulo inferior izquierdo. No se observa imágenes de condensación. Pequeño quiste subpleural en el lóbulo inferior izquierdo, inespecífico. Superficies pleurales y pericardio sin alteraciones. No se observan linfonodos mediastínicos aumentados de tamaño. Acentuada escoliosis dorsal medio - inferior de convexidad izquierda, que determina asimetría de la caja torácica, con el hemitórax derecho de menor tamaño.
Impresión: Extensas malformaciones arteriovenosas y de la pared toracoabdominal, de predominio derecho, según lo descrito, concordante con diagnóstico de referencia. Severa escoliosis dorsal.